Informe de TC de tórax
Hallazgos: Árbol traqueo-bronquial principal permeable. Regresión significativa de los focos de condensación parcheados bilaterales. No han aparecido nuevos focos de condensación. Enfermedad pulmonar intersticial caracterizado opacidades en vidrio esmerilado difuso bilateral con patrón en mosaico que puede corresponder a atrapamiento aéreo y opacidades reticulares periféricas bilaterales de predominio en los lóbulos inferiores, asociado a bronquiectasias y bronquiolectasias por tracción, de similar distribución que en estudio previo. No se observa panal. No se observa derrame pleural. Persiste leve derrame pericárdico. Corazón de tamaño aumentado, sin cambios. Calcificación valvular mitral y aórtica. Grandes vasos mediastínicos de trayecto y calibre normales. Ateromatosis cálcica de la aorta y coronarias. No se observa adenopatías mediastínicas. Esqueleto torácico sin lesiones traumáticas ni infiltrativas evidentes.
Impresión: Regresión significativa de los focos de condensación parcheados bilaterales, visibles en estudio previo. Enfermedad pulmonar intersticial difusa, sin variación. Leve derrame pericárdico. Cardiomegalia. Ateromatosis aorto- coronaria.